Tomografía computada de tórax

Hallazgos:
Árbol tráqueo-bronquial principal permeable. No se observa focos de condensación. Opacidades reticulares periféricas distribuidas en todos los lóbulos, sin un claro predominio, asociado a opacidades difusas en vidrio esmerilado en esta misma zona y engrosamiento peribroncovascular. Se observa un nódulo sólido de 7 mm en el segmento anterior del lóbulo superior derecho (Imagen 133 serie 1). Bandas atelectásicas en el segmento medial del lóbulo medio. Superficies pleurales y pericardio sin alteraciones. Corazón de tamaño normal. Aorta ascendente levemente aumentada de calibre, mide hasta 41 mm. El tronco de la arteria pulmonar mide 31 mm. Linfonodos mediastínicos aumentados de tamaño, de hasta 10 mm (ventana aortopulmonar). Moderada distensión del esófago inferior con gas, sin contenido alimentario en su interior. Esqueleto torácico sin lesiones óseas traumáticas ni infiltrativas evidentes. Imagen quística renal derecha sin cambios.

Impresión diagnóstica:
Signos enfermedad pulmonar intersticial con fibrosis predominante, y respeto relativo a las bases pulmonares (signo de inconsistencia para neumonía intersticial usual). Nódulo pulmonar derecho de naturaleza indeterminada. Leve aumento calibre de la aorta ascendente y de la arteria pulmonar. Ateromatosis aorto-coronaria.